Tomografía computada de tórax

Hallazgos:
Árbol traqueo-bronquial principal permeable. Dilatación de la tráquea. Bronquiectasias por tracción bibasales y leve reticulado subpleural. Bronquiectasias cilíndricas leves en el lóbulo inferior izquierdo Pulmones sin imágenes de condensación. Nódulo pulmonar pericisural calcificado (imagen 98). Enfisema centrolobulillar y paraseptal difuso, bulas de hasta 6 cm. Superficies pleurales y pericardio sin alteraciones. Corazón de tamaño normal. Pequeña calcificación y engrosamiento de la válvula aórtica. Grandes vasos mediastínicos de trayecto y calibre normales. Carótida izquierda emerge desde tronco braquiocefálico. Aterosclerosis aórtica con algunas placas complejas y aterosclerosis de troncos supraaórticos. No se observa dilatación de arterias bronquiales. No se observan linfonodos mediastínicos aumentados de tamaño. Linfonodos hiliares izquierdos calcificados. Esqueleto torácico sin lesiones traumáticas ni infiltrativas evidentes. Foco de enostosis en cabeza humeral izquierda.

Impresión diagnóstica:
Enfisema centrolobulillar y paraseptal moderado con leve fibrosis basal. Leves bronquiectasias cilíndricas en el lóbulo inferior izquierdo. Ateromatosis aórtica.